Informe de TC de tórax
Hallazgos: Árbol traqueo-bronquial principal permeable. Pulmones adecuadamente insuflados, sin imágenes de condensación. Pequeño nódulo de 4 mm en segmento basal posterior del LID (imagen 175), inespecífico. No se observan nódulos mayores de 3 mm. Finas bandas atelectásicas en e la base derecha. No se observa derrame pleural. Corazón de tamaño normal. Stent en la DA. Algunas calcificaciones en coronaria derecha y circunfleja. Pericardio sin alteraciones Grandes vasos mediastínicos de trayecto y calibre normales. Escasas calcificaciones en el arco aórtico y en origen de la arteria subclavia izquierda. No se observan linfonodos mediastínicos aumentados de tamaño. Esqueleto torácico sin lesiones destructivas evidentes Incidentalmente se observan múltiples cálculos vesiculares calcificados en segmentos visibles del abdomen.
Impresión diagnóstica: Ateromatosis aorto-coronaria y de vasos supraaórticos. Colecistolitiasis.